Descripción de hallazgos: Árbol traqueo-bronquial principal permeable. No se observan focos de condensación ni nódulos de aspecto sospechoso. Pequeñas opacidades lineales de aspecto cicatricial en segmento basal anterior del LID, sin cambios respecto a estudio previo. Superficies pleurales y pericardio sin alteraciones. Corazón de tamaño normal. Grandes vasos mediastinicos de trayecto y calibre normales. Mediastino anterior con tejido tímico sin cambios respecto a estudio previo. No se observan linfonodos mediastínicos aumentados de tamaño ni lesiones óseas de aspecto agresivo.
Impresión: Estudio sin evidencias de diseminación secundaria intra-torácica.